Informe de TC de tórax
Descripción de hallazgos: Árbol traqueo-bronquial principal permeable. Engrosamiento bronquial bilateral con imágenes de impactación mucosa en ambos lóbulos inferiores. Focos de relleno alveolar en el segmento basal posterior y superior del lóbulo inferior izquierdo, de distribución predominante peribronquial, con tenues opacidades en vidrio esmerilado adyacentes. Múltiples opacidades nodulares centrolobulillares y focos en vidrio esmerilado bilaterales, ubicados en el lóbulo superior derecho y en el campo pulmonar izquierdo. Atelectasia subsegmentaria basal izquierda. Superficies pleurales y del pericardio sin alteraciones. Corazón de tamaño normal. Grandes vasos mediastínicos de calibre conservado. Linfonodos mediastínicos menores de 10 mm. Esqueleto torácico sin lesiones óseas infiltrativas. Cambios degenerativos dorsolumbares. Hernia hiatal pequeña. Lesión nodular en el plano dermo-epidérmico de la región dorsal derecha de 30 mm.
Impresión: Neumonía multifocal, con foco de condensación de mayor tamaño en lóbulo inferior izquierdo y múltiples pequeñas opacidades en vidrio esmerilado bilaterales. Si bien se observan signos de compromiso inflamatorio de la vía aérea, dado el antecedente de neutropenia febril, considerar dentro de las posibilidades compromiso angioinvasivo.